Tomografía computada de tórax
ANTECEDENTES CLINICOS. No se dispone. HALLAZGS. Árbol traqueo bronquial principal permeable. Extenso derrame pleural derecho, asociado a desviación contralateral del mediastino y colapso pulmonar derecho. No se identifica condensación pulmonar izquierda. Aorta torácica y troncos arteriales supraaórticos de calibre normal y permeables. No se identifican linfoadenopatías mediastínicas. Corazón de tamaño normal, sin derrame pericárdico.
Impresión: Derrame pleural masivo derecho, asociado a colapso pulmonar ipsi lateral y desviación mediastínica contralateral.